Hallazgos: Examen con buena opacificación de la arteria pulmonar y sus ramas. No se observan defectos de llene en el árbol arterial pulmonar compatibles con trombos. El tronco de la arteria pulmonar mide 22 mm de diámetro. Resto de los vasos mediastínicos sin alteraciones. Cámaras cardíacas con relación VD/VI menor a 1. Se observa aumento de grosor de las paredes del ventrículo izquierdo. Ateromatosis de arterias coronarias. Árbol tráqueo bronquial principal permeable, con engrosamiento de las paredes bronquiales. Pulmones sin imágenes de condensación ni nódulos sospechosos. Atelectasias bibasales mayores a derecha. Superficies pleurales y pericardio sin alteraciones. No se observan linfonodos mediastínicos aumentados de tamaño, algunos presentan calcificaciones. Esqueleto torácico sin lesiones traumáticas ni infiltrativas evidentes. Espondilosis dorsal Pequeña hernia hiatal por deslizamiento.
Impresión: Examen sin evidencias de tromboembolismo pulmonar. Atelectasias bibasales. Hipertrofia ventricular izquierda. Ateromatosis coronaria. Hernia hiatal.